Informe de TC de tórax
Hallazgos: El nódulo pulmonar derecho descrito en estudio previo no presenta cambios en su morfología ni tamaño. En este control se también se observan algunas otras opacidades nodulares, la mayoría de ellas subpleurales que tampoco presentan variaciones. No han aparecido otros nódulos pulmonares. No se observa compromiso intersticial. En el mediastino los grandes vasos presentan configuración y calibre normal. No se observan linfonodos mediastínicos aumentados de tamaño.
Impresión: Examen sin cambios al comparar con estudio previo.